TC de tórax

Hallazgos:
Aorta torácica permeable y de calibre normal, no se observa placas ateromatosas de aspecto vulnerable. Tampoco flap de disección ni hematoma parietal. Troncos supraaórticos permeables y de calibre normal. Muy finas calcificaciones en parietales en la aorta, en el anillo mitral y en las arterias coronarias. No se observa defectos de llene categóricos de la arteria pulmonar compatibles con trombos. Tronco de la arteria pulmonar de 23 mm de diámetro. Cámaras cardíacas de tamaño conservado, con relación VD/VI menor a 1. No han aparecido linfonodos mediastínicos aumentados de tamaño. No se observa derrame pleural ni pericárdico. Pequeños engrosamientos pleuroparenquimatosos en los lóbulos superiores, inespecíficos. Árbol traqueobronquial principal permeable. No se observa imágenes de condensación ni ha aparecido nódulos pulmonares de aspecto sospechoso. Enfisema pulmonar centrolobulillar leve bilateral, de similar cuantía en estudio previo. Leve enfisema paraseptal. Esqueleto torácico sin lesiones de aspecto agresivo. Pequeños focos escleróticos costales derechos, sin cambios, inespecíficos.

Impresión diagnóstica:
Sin evidencia de enfermedad ateromatosa aórtica significativa. Enfisema pulmonar. No se observa diseminación torácica.